Tomografía computada de tórax

Hallazgos:
Tráquea y bronquios principales permeables, de calibre normal. Se observa mejor expansión de ambos campos pulmonares, con atelectasia de los segmentos basales posteriores izquierdos, de menor magnitud que estudio previo. Ha disminuido el derrame pleural, actualmente de leve cuantía a izquierda y laminar derecho. El foco de contusión pulmonar izquierdo es de menor magnitud, persistiendo un área de vidrio esmerilado en el segmento ápico-posterior del LSI, con mínimo neumotórax contenido adyacente, de menor cuantía. Fracturas costales desde el 2° al 9° arcos costales izquierdas, con fracturas dobles a nivel del 3°, 4°, 5° y 6° arcos costales, sin cambios. Corazón de tamaño normal. No se observa derrame pericárdico. Grandes vasos mediastínicos de trayecto y calibre normales. Ateromatosis cálcica de aorta y de arterias coronarias. No se observan linfonodos mediastínicos aumentados de tamaño. No se observa enfisema subcutáneo. Vesícula biliar sobredistendida, de pared fina, sin cambios inflamatorios circundantes. Bazo de tamaño normal, con un área nodular de mayor realce de aspecto heterogéneo. No se observan colecciones adyacentes ni líquido peritoneal en hemiabdomen superior.

Impresión:
Control de fracturas costales, con remisión parcial del derrame pleural bilateral, del pequeño neumotórax izquierdo, de los segmentos atelectásicos y del foco de contusión pulmonar. Fracturas costales del 2° al 9° arcos costales, sin cambios. Alteración del realce focal a nivel esplénico, pudiera corresponder dado antecedente clinico a foco contuso-laceracion con pequeño hematoma intraprenquimatoso. No hay colección ni hematoma periesplenico. De estimarse necesario clínicamente pudiera ser de utilidad angiotac de abdomen.